Hallazgos: La aorta torácica presenta un flap de disección después del nacimiento de la arteria subclavia izquierda, con lumen falso parcialmente trombosado a nivel del tórax, el cuál se extiende hasta la bifurcación de las arterias ilíacas. A nivel del del anillo valvular mide 28 mm, en el plano sinusal 39 mm, la unión sinotuibular 31 mm, aorta ascendente 27 mm y aorta descendente 44mm. Después del nacimiento de las arterias renales, presenta un hematoma periaórtico parcialmente contenido, que se extiende hasta las arterias ilíacas, y que en su máximo diámetro mide 72 mm, sin evidencias de sangramiento activo. El tronco celíaco, arterias mesentérica superior y renal izquierda nacen desde el lumen verdadero, y la arteria renal derecha del lumen falso. Tronco de la arteria pulmonar de 28 mm de diámetro. Corazón de tamaño normal. No identifico derrame pericárdico. Linfonodos mediastínicos de tamaño normal. Leve a moderado derrame pleural izquierdo. Árbol traqueo-bronquial principal permeable. Pulmones adecuadamente insuflados. Foco de condensación atelectásico en el lóbulo inferior izquierdo Leve a moderada hidroureteronefrosis bilateral, con catéter de pigtail. Leve cantidad de líquido peritoneal.
Impresión: Disección aórtica Stanford B, asociado a un hematoma periaórtico parcialmente contenido en abdomen y leve a moderado derrame pleural izquierdo. Leve a moderada hidroureteronefrosis bilateral, con catéter de pigtail. Doble j. Leve cantidad de líquido peritoneal.